Tomografía computada de tórax

Hallazgos:
Se obtiene contraste adecuado de la arteria pulmonar y sus ramas hasta el nivel segmentario. El tronco de la arteria pulmonar se observa de calibre normal. Defecto de llene completamente oclusivo en la rama del segmento anterior del lóbulo superior izquierdo, extendiéndose hacia la rama interlobar como un defecto central . Cámaras cardiacas de tamaño normal. Relación ventrículo derecho - ventrículo izquierdo menor a uno. Neumopericardio y neumomediastino de escasa cuantía. Focos de condensación periféricos en ambos lóbulos inferiores más evidente a izquierda compatibles con fenómenos atelectásicos. También se observa algunas atelectasias subsegmentarias en los lóbulos inferiores. El árbol traqueobronquial principal se observa permeable. Sonda transesofágica avanzada hasta abdomen con su extremo distal a nivel de cámara gástrica.

Impresión diagnóstica:
Tromboembolismo pulmonar. Neumomediastino y neumopericardio.